Hallazgos: Se logra adecuado contraste a nivel de arteria pulmonar y sus ramas segmentarias. No se identifican defectos de llene endoluminales compatibles con trombos. Arteria pulmonar de calibre normal, mide hasta 28 mm de diámetro máximo. La relación ventrículo derecho - ventrículo izquierdo es menor a 1 y no se observa desviación del tabique interventricular hacia la izquierda. Aorta toráxica, sin defectos de llene ni flap sugerente de disección. Troncos arteriales supra aorticos y arteria pulmonar de calibre normales y permeables. Corazón de tamaño normal, sin derrame pericardico. Árbol tráqueo-bronquial principal de calibre normal y permeable. Pulmones bien insuflados, sin condensación ni nódulos. No hay derrame pleural ni neumotórax. No se observa linfonodos aumentados de tamaño. El tejido oseo presenta densidad heterogenea, con areas de perdida del trabeculado, hallazgos visibles, en costillas, vertebras y esternon. Incidentalmente se identifica densidad de partes blandas en articulación costo vertebral de la 12° costilla derecha que mide 2,8 cm de aspecto lítico, que compromete la cortical costal e impronta en pedículo vertebral ipsilateral.
Impresión: Examen negativo para diseccion aortica y tromboembolismo pulmonar. Lesion de densidad de partes blandas en articulacion costo vertebral derecha. Los hallazgos descritos en tejido oseo son inespecificos, podrian corresponder a lesiones de reemplazo. Se sugiere evaluar con estudio dirigido.